Informe de TC de tórax
Hallazgos: Examen realizado con administración de contraste oral. Se ha instalado una prótesis esofágica, con extremo proximal distal a la carina y extremo distal en la porción proximal del estómago. Mínima cantidad de contraste oral periprotésico en su tercio medio y distal, con algunas burbujas de gas, y presencia de material de contraste en el drenaje más caudal. Leve cantidad de gas periesofágico. Dos tubos de drenaje esofágicos y sonda enteral, sin cambios de posición. Se ha intalado un tubo de drenaje pleural derecho, con extremo distal a nivel de T12, con leve hidroneumotórax. Se asocia a extenso enfisema de partes blandas del cuello, extremidad superior, pared torácica y abdominal derechas. Derrame pleural izquierdo laminar, sin cambios. Se ha retirado catéter venoso yugular derecho. Árbol traqueo-bronquial principal permeable con engrosamiento de las paredes bronquiales. Reexpansión parcial del LID, con engrosamiento de los septos interlobulillares, posiblemente por edema exvacuo. Persisten algunas áreas de edema loculado a este nivel. Resto sin cambios significativos.
Impresión: Control de perforación esofágica, con prótesis in situ, con leve cantidad de gas periprotésico, y contraste oral extraluminal, y en uno de los tubos de drenaje . Leve hidroneumotórax derecho, con tubo de pleurostomía, asociado a extenso enfisema de partes blandas. Resto sin cambios significativos.